Descripción de hallazgos: Árbol traqueo-bronquial principal permeable. Pulmones adecuadamente insuflados, sin imágenes de condensación. Opacidad lineal parcialmente calcificada en el segmento basal posterior izquierdo (Imagen 218), probablemente residual. Atelectasia parcial del lóbulo medio. No se observa derrame pleural. Placas pleurales calcificadas en relación al segmento basal posterior derecho, inespecíficas. Corazón de tamaño normal. Válvula aórtica protésica. Pericardio sin alteraciones. Grandes vasos mediastínicos de trayecto y calibre normales. Placas ateromatosas parcialmente calcificadas en aorta, coronarias y vasos supraaórticos, destacando placas de aspecto vulnerable en tronco innominado y carótida izquierda. Linfonodo pretraqueal derecho y subcarinal de 10 mm. Un linfonodo calcificado de 6 mm adyacente a la aorta descendente. Esqueleto torácico sin lesiones traumáticas ni destructivas. Cambios degenerativos multisegmentarios, más evidentes en la columna lumbar. Alambres de esternotomía continuos.
Impresión diagnóstica: Opacidad basal izquierda de aspecto residual. Placas pleurales calcificadas de aspecto residual a derecha. Significativa elevación del diafragma derecho ¿parálisis diafragmática?. Linfonodos mediastínicos en el límite superior de lo normal. Ateromatosis aórtica y de vasos supraaórticos.